Hallazgos:
Arbol tráqueo bronquial principal permeable. Importante reducción del derrame pleural derecho, que se encuentra loculado. Ha aparecido leve derrame pleural izquierdo. Foco de condensación heterogéneo hipodenso en el lóbulo inferior derecho, que se acompaña de engrosamiento del intersticio periférico y peribroncovascular. Atelectasia parcial del lóbulo medio. Cambios de aspecto cicatricial en ápices pulmonares, con presencia de calcificaciones a izquierda, sin cambios respecto a examen previo. Nódulos pulmonares bilaterales sin cambios. Adenopatías supraclaviculares, axilares bilaterales mayores a derecha, paratraqueales superiores e inferiores bilaterales, subcarinales, mamarias bilaterales, hiliares y paracardíacas derechas de hasta 18 mm. Corazón de tamaño normal. Pericardio sin alteraciones. Grandes vasos mediastínicos de trayecto y calibre normales. No se observan lesiones óseas destructivas. Vía venosa yugular izquierda con su extremo en vena cava superior., Drenaje pleural derecho, con extremo en la región basal y anterior. Sonda enteral con extremo intraabdominal. Aumento de la densidad del tejido adiposo subcutáneo compatible con edema.

Impresión:
Moderado derrame pleural derecho loculado, de menor cuantía respecto a examen previo. Leve derrame pleural izquierdo. Foco de condensación en lóbulo inferior derecho. Adenopatías supraclaviculares, axilares y mediastínicas bilaterales sin cambios.